DESCRIPCIÓN DE HALLAZGOS: Árbol tráqueo-bronquial principal permeable. Grandes vasos mediastínicos de trayecto y calibre normal. Abundantes placas calcificadas en las paredes aorticas y vasos supraaórticos. Linfonodos mediastínicos aumentados de tamaño, sin cambios con respecto a examen previo. Fibrosis pulmonar bilateral de distribución predominantemente cortical, caracterizada por la presencia de panal, líneas irregulares y retículo intralobulillar asociado a bronquiectasias por tracción y algunas imágenes de enfisema. Aumento de la atenuación en vidrio esmerilado en áreas pulmonares no comprometidas por la fibrosis (particularmente lóbulos superiores), no presentes en examen previo. Nódulo de 8 mm, subpleural no calcificado, en el segmento posterior del lóbulo superior derecho, sin cambios. Nódulo plano de 7 mm de diámetro en el segmento lingular superior, sin variaciones. No se observa derrame pleural. Corazón de tamaño normal. Tronco de la arteria pulmonar de calibre en el limite normal superior.
IMPRESIÓN: Fibrosis pulmonar con características compatibles con UIP. La aparición de áreas de atenuación en vidrio esmerilado pueden corresponder a una exacerbación de su cuadro de base o a infección por germen oportunista.